Tomografía computada de tórax
Hallazgos: Traquea y bronquios principales de calibre normal, con escasas secreciones. Pulmones adecuadamente insuflados. Se observa un pequeño nódulo de 2 mm periférico en el segmento lateral del lóbulo medio y otro de 3 mm en el segmento superior de la língula. No se observan focos de condensación. Grandes vasos mediastínicos de trayecto y calibre habituales. No se observan adenopatías mediastínicas, hiliares ni parietales. Corazón de tamaño normal. No se observa derrame pericárdico. No se observa derrame pleural ni neumotórax. Estructura ósea sin hallazgos relevantes que consignar.
Impresión: Pequeños nódulos pulmonares de naturaleza indeterminada.